Hallazgos:
Examen técnicamente adecuado, con buena opacificación de la arteria pulmonar y sus ramas. No se observan defectos de llene en el árbol arterial pulmonar que sugieran trombos. Tronco de la arteria pulmonar de 30 mm de diámetro. Cámaras cardiacas de tamaño conservado, con relación VD/VI < 1. Grandes vasos mediastínicos sin alteraciones. Adenopatía sub aórtica de 12 mm, sin cambios. Derrame pleural bilateral, leve a derecha y moderado a izquierda, de leve menor magnitud. Pericardio sin alteraciones. Árbol traqueo-bronquial principal permeable. Pulmones sin imágenes de condensación ni nódulos mayores de 5 mm. Atelectasia segmentos basales posteriores de lóbulos inferiores, de leve menor magnitud. Persisten algunas opacidades en vidrio esmerilado perihiliares bilaterales, con disminución del engrosamiento septal liso bilateral. Esqueleto torácico sin lesiones destructivas ni infiltrativas evidentes. Catéter venoso derecho con extremo en vena cava superior, sin cambios de posición. Sonda enteral avanzada a abdomen.

Impresión:
Examen sin evidencias de tromboembolismo pulmonar. Remisión parcial de los signos de congestión pulmonar con persistencia de las opacidades en vidrio esmerilado perihiliares bilaterales. Atelectasia de lóbulos inferiores y derrame pleural bilateral, de leve menor magnitud. Resto del examen sin cambios significativos.